Informe de TC de tórax
Hallazgos Árbol traqueo bronquial principal permeable Pulmones adecuadamente insuflados, sin imágenes de condensación ni nódulos. Superficies pleurales y pericardio sin alteraciones Corazón de tamaño normal Grandes vasos mediastínicos de trayecto y calibre normales No se observan linfonodos hiliares ni mediastínicos aumentados de tamaño Esqueleto torácico sin lesiones traumáticas ni destructivas Nódulo mamario derecho de 11 x 15 mm
Impresión: Nódulo mamario derecho, se sugiere evaluar dirigidamente .